INFORME DE TC DE TÓRAX

DESCRIPCIÓN DE HALLAZGOS:
Árbol traqueo-bronquial principal permeable. Estabilidad de los nódulos pulmonares, los que miden 4 mm en el lóbulo medio (imagen 239) y 3 mm en los segmentos basales anteromedial y posterior del LII (imagen 244 y 250). Superficies pleurales y pericardio sin alteraciones. Corazón de tamaño normal. Grandes vasos mediastínicos de trayecto y calibre normales. Reservorio de quimioterapia en la región pectoral derecha con extremo distal del catéter en aurícula derecha. No se observa linfonodos mediastínicos aumentados de tamaño. Esqueleto torácico sin lesiones traumáticas ni infiltrativas evidentes.

IMPRESIÓN:
Control de nódulos pulmonares, sin cambios.